Informe de TC de tórax

Antecedente: Neumopatía. Esclerodermia. Se cuenta con tomografía del año 2009. Elevado. Han aumentado los signos de fibrosis pulmonar al comparar con estudio anterior. Estos corresponden a focos de panalización y bronquiectasias por tracción de distribución periférica y peribroncovascular, parcheada, de predominio en los lóbulos superiores y mayor en el pulmón derecho. Estas alteraciones se observan en las mismas zonas en donde previamente había sólo vidrio esmerilado y en otras ha aumentado el compromiso fibroso. En el LSD se observa un área de ocupación del espacio aéreo, con retracción y bronquiectasias arrosariadas en su espesor, que puede corresponder a una área de extensa fibrosis o una infección sobreagregada. No se observan nódulos sospechosos. Leve derrame pleural izquierdo. Grandes vasos del mediastino de trayecto y calibre conservado. Aterosclerosis aórtica, de troncos supraaórticos, especialmente destacado en el tronco braquiocefálico. Aterosclerosis coronaria. Corazón de tamaño normal. Linfonodos mediastínicos levemente aumentados de tamaño, sin variaciones. Linfonodos mediastínicos e hiliares derechos calcificados. Esófago distendido y con gas en la región media. No se observan lesiones óseas.

Impresión:
Enfermedad pulmonar intersticial fibrosa con patrón inconsistente con UIP, con signos de progresión al comparar con estudio anterior. Focos de ocupación del espacio aéreo del LSD que puede corresponder a extensa fibrosis o un foco de infección sobreagregado. Leve derrame pleural izquierdo. Aterosclerosis aórtica y coronaria.